Hallazgos: Vía aérea principal permeable. Enfermedad pulmonar difusa fibrosante caracterizada por reticulo intralobulillar y bronquiolectasias por tracción, sin panal. El compromiso es periférico y peribroncovascular, sin gradiente craneo caudal. Como elementos asociados, se observa vidrio esmerilado y lobulillos hipertransparentes. Las imágenes nodulares y densidades centrolobulillares en árbol en brote de TC previa han remitido. Nódulos pulmonares calcificados de menos de 4 mm. sin cambios. No se observa derrame pleural. Corazón de tamaño normal. Grandes vasos mediastínicos de trayecto y calibre normal. Ateromatosis aortica y coronaria. Linfonodos mediastínicos sin cambios respecto a examen previo. Esqueleto torácico sin lesiones destructivas. Marcapasos con electrodo llegando a ventrículo derecho.
Impresión diagnóstica: Enfermedad pulmonar intersticial fibrosante, con patrón no consistente con UIP. Considerar neumonitis por hipersensibilidad en el diagnóstico diferencial . Desaparición de las imagenes nodulares visibles en examen previo. Ateromatosis aortica y coronaria.